Tomografía computada de tórax

Hallazgos:
Examen limitado por artefacto de movimiento respiratorio y adquisición en espiración. Tráquea y bronquios fuentes permeables. Ocupación completa por contenido hipodenso del bronquio para el lóbulo inferior izquierdo y de bronquios segmentarios del lóbulo inferior derecho. Foco de condensación mal delimitado en el segmento anterior del lóbulo superior izquierdo y en el segmento posterior del lóbulo superior derecho. Atelectasia parcial del lóbulo inferior derecho y completa del lóbulo inferior izquierdo. Enfisema pulmonar paraseptal y centrolobulillar bilateral leve. Derrame pleural bilateral moderado, mayor a izquierda, este último de contornos convexos, especialmente hacia el lóbulo superior. Grandes vasos mediastínicos permeables y de calibre conservado. Calcificaciones parietales aórticas y en los troncos supraaórticos. Catéter yugular derecho con extremo distal en vena cava superior. Corazón de tamaño normal. Calcificaciones coronarias. No se observa derrame pericárdico. Tiroides aumentada de tamaño, con nódulos bilaterales. No se observa adenopatías mediastínicas. Esqueleto torácico sin lesiones destructivas. Signos de daño hepático crónico hipertensión portal, con aumento de la ascitis, que es de cuantía severa. Lesiones focales hepáticas descritas en tomografía de abdomen previa. Quistes renales derechos.

Impresión:
Focos de condensación en lóbulos superiores. Atelectasia completa del lóbulo inferior izquierdo y parcial del lóbulo inferior derecho, con signos de obstrucción bronquial por secreciones. Derrame pleural bilateral moderado, con signos de loculación a izquierda. Enfisema pulmonar. Ateromatosis aortocoronaria. Bocio nodular.